TC DE TÓRAX

HALLAZGOS:
Vía aérea principal permeable. No se observa focos de condensación ni nódulos pulmonares mayores de 4 mm. Opacidades irregulares periféricas en el lóbulo superior derecho, asociada a algunas bronquiolectasias por tracción y signos de disminución de volumen sugerentes de cambios post actínicos. No se observa derrame pleural. Grandes vasos mediastínicos permeables y de calibre normal. Corazón de tamaño normal. Linfonodos mediastínicos de tamaño normal. No se observa adenopatías axilares. Imagen ovalada con densidad de líquido en el tejido adiposo subcutáneo de la región axilar izquierda, de 18 x 13 mm. Otra imagen de similares características y límites mal definidos se identifica en el espesor del tejido mamario izquierdo en el cuadrante superointerno, de aproximadamente 34 x 15 mm. Esqueleto torácico sin lesiones destructivas.

IMPRESIÓN:
Examen sin evidencias de diseminación de enfermedad de base. Colecciones líquidas mamaria y subcutánea axilar izquierdas, posiblemente en contexto post quirúrgico.